Hallazgos: Arbol tráqueo bronquial principal permeable. Pulmones sin imágenes de condensación. Pequeño nódulo en vidrio esmerilado en el segmento apicoposterior del lóbulo superior izquierdo de 5 mm, inespecífico. Superficies pleurales y pericardio sin alteraciones. Corazón de tamaño normal. Calcificaciones coronarias. Grandes vasos mediastínicos de trayecto y calibre normales. Placas de ateroma parcialmente calcificadas de la pared de la aorta. No se observa linfonodos mediastínicos aumentados de tamaño. Esqueleto torácico sin lesiones destructivas.
Impresión: Ateromatosis aórtica y de arterias coronarias.